Informe de TC de tórax

Hallazgos:
Árbol tráqueo-bronquial principal permeable. Grandes vasos mediastínicos de trayecto y calibre normal. No se observa imágenes sugerentes de trombo en el lecho arterial pulmonar. Nódulo sólido de 6 mm de diámetro en el segmento anterior del lóbulo superior derecho. No se observa derrame pleural. No se observa linfonodos mediastínicos aumentados de tamaño. Corazón de tamaño normal.

Impresión:
Pequeño nodulo pulmonar de naturaleza indeterminada. No se observa alteraciones en mediastino.